TC de tórax
Hallazgos: Vía aérea principal permeable. No se observa imágenes de condensación. Persiste sin variaciones el nódulo pericisural de 5 mm en el segmento lateral del lóbulo medio (imagen 152). No han aparecido nuevos nódulos. Superficies pleurales y pericárdica sin alteraciones. Corazón de tamaño normal. Grandes vasos mediastínicos de calibre y trayecto normales. No se observa linfonodos mediastínicos aumentados de tamaño. Los pequeños nódulos mediastínicos paratraqueal y paratraqueal posterior izquierdos de 2 mm y 6 mm, no han variado significativamente en tamaño. Esqueleto torácico sin lesiones destructivas ni infiltrativas evidentes.
Impresión: Pequeño nódulo pulmonar derecho, sin variaciones. Nódulos paratraqueales izquierdos sin cambios.